Tomografía computada de tórax

Hallazgos:
Tráquea y bronquios principales permeables. Nódulo de 5 mm del segmento apical del lóbulo superior izquierdo. Pequeño foco de relleno alveolar medial del lóbulo medio. No hay derrame pleural ni pericárdico. No observo neumotórax. En el mediastino no se observa linfonodos mayores de 10 mm, hay varios linfonodos calcificados en relación a la vena subclavia izquierda. No observo colecciones mediastínicas.

Impresión diagnóstica:
Pequeño nódulo pulmonar indeterminado en el lóbulo superior izquierdo. Pequeño foco de condensación del lóbulo medio.